Tomografía computada de tórax
Descripción de hallazgos: La lesión del ápice pulmonar izquierdo, en el control actual mide 2.4 cm. Dos lesiones del segmento ápico posterior del lóbulo superior izquierdo en el control presente miden 1.25 y 1.12 cm. La lesión periférica del segmento apical del lóbulo superior derecho mide 1.58 cm (ha aumentado discretamente de tamaño respecto al control previo donde media 1.37 cm). Las dos lesiones de mayor tamaño del lóbulo superior derecho no han variado significativamente y persisten con diámetros de 5-6 cm. La mayoría de las otras lesiones visibles, sólidas en vidrio esmerilado, distribuidas difusamente en ambos campos pulmonares no ha variado en forma significativa. No se observa compromiso intersticial pulmonar sugerente de linfangitis. En el mediastino no hay adenopatías. Aorta y arteria pulmonar de calibre normal.
Impresión diagnóstica: Control de neoplasia pulmonar, sin variaciones significativas respecto a control previo, solo una de las lesiones medidas en el estudio previo ha presentado un discreto aumento de su tamaño (lóbulo superior derecho):